INFORME DE TC DE TÓRAX
HALLAZGOS: Vía aérea principal permeable y de calibre conservado. No se observa focos de condensación ni nódulos pulmonares de carácter sospechoso. Sin derrame pleural. Leve engrosamiento pleuroparenquimatoso apicoposterior bilateral, mayor a derecha. Grandes vasos mediastínicos de trayecto y calibre habitual. Ateromatosis cálcica aórtica. Corazón de tamaño normal, sin derrame pericárdico. No se observa adenopatías mediastínicas. Prótesis mamarias. Pequeña calcificación del tejido glandular mamario derecho. Sin lesiones óseas de aspecto agresivo. Pequeña hernia hiatal por deslizamiento.
IMPRESIÓN: Ateromatosis aórtica. Hernia hiatal.